Tomografía computada de tórax

Descripción de hallazgos:
Vía aérea principal permeable. Tubo traqueal con extremo distal insinuado en bronquio fuente derecho. Atelectasia completa del lóbulo inferior izquierdo. Atelectasia y pequeño foco de relleno alveolar de densidad heterogénea en la base pulmonar derecha. Enfisema pulmonar paraseptal y centrolobulillar bilateral moderado y algunos quistes pulmonares en los lóbulos superiores. No se observa derrame pleural ni neumotórax. Placas de ateroma calcificadas parietales aórticas y en troncos supraaórticos, que en el origen de arteria subclavia izquierda determinan una disminución de calibre de aproximadamente 50%. Defecto de llene en rama arterial pulmonar para el segmento basal posterior del lóbulo inferior derecho compatible con trombo, en este estudio no angiográfico. Tronco arterial pulmonar de calibre normal. Dilatación de arteria bronquial hasta 3 mm con origen en el arco aórtico, que se dirige al hilio derecho. Calcificaciones coronarias. Corazón de tamaño normal. No se observa derrame pericárdico. Tejido con densidad partes blandas peribroncovascular en el hilio derecho que se extiende al mediastino antecedente. Esqueleto torácico sin lesiones infiltrativas. Acuñamiento anterior del cuerpo vertebral L1. Nódulo intramuscular escapular derecho capsulado de 29 mm, con densidad de tejido adiposo, posiblemente lipoma.

Impresión diagnóstica:
Tromboembolismo pulmonar segmentario basal derecho sin signos de sobrecarga ventricular derecha. Pequeño foco de relleno alveolar basal derecho que puede corresponder a infarto - hemorragia pulmonar. Tejido con densidad partes blandas hiliar derecho y mediastínico, que puede ser de origen neoplásico. Moderado enfisema pulmonar. Atelectasia del lóbulo inferior izquierdo. Tubo traqueal en posición baja. Ateromatosis aortocoronaria y de troncos supraaórticos. Dilatación de arterias bronquiales. Acuñamiento de L1.